INFORME DE TC DE TÓRAX

DESCRIPCIÓN DE HALLAZGOS:
Tráquea y bronquios principales permeables. Grandes vasos mediastínicos de trayecto y calibre normal. Pulmones bien insuflados, sin imágenes de condensación. Tenues densidades pulmonares, nodulos pulmonares y areas e engrosamiento pleural sin cambios No se observan linfonodos mediastínicos aumentados de tamaño. Corazón de tamaño normal. Calcificaciones en territorio de arteria coronaria izquierda. Ateromatosis aórtica. Tiroides aumentado de tamaño, con aparición de pequeños nodulos hipodensos en ambos lóbulos Opacidades quísticas hepáticas, la mayor de las cuales mide 10 x 7 cm

IMPRESIÓN:
Nódulos pulmonares y engrosamientos pleurales sin cambios. Ateromatosis aórtica y coronaria Quistes hepáticos. Bocio multinodular.